Informe de TC de tórax
Hallazgos: Tráquea y bronquios permeables y de calibre normal. Parénquima pulmonar de estructura normal. No se observan focos de consolidación ni nódulos. Superficies pleurales normales. Corazón de tamaño normal. La aorta ascendente mide 27 mm y la descendente 19 mm. La arteria pulmonar principal mide 23 mm. Linfonodos cervicales de tamaño normal.
Impresión: Examen sin evidencias de diseminación secundaria intratorácica.